TC DE TÓRAX

DESCRIPCIÓN DE HALLAZGOS:
Árbol traqueo bronquial principal permeable. No se observa focos de condensación. Pequeños nódulos pulmonares bilaterales, de hasta 4 mm, sin cambios respecto a estudio de diciembre de 2015. No se observa el nódulo pulmonar del segmento basal lateral del lóbulo inferior derecho (antecedente quirúrgico), en su lugar, se observa algunas bandas parenquimatosas de aspecto residual. Bandas atelectásicas pulmonares derechas. Engrosamiento pleural irregular y nodular derecho concéntrico, que determina disminución de volumen del campo pulmonar ipsilateral, con área de mayor grosor en la región medial del lóbulo inferior derecho de aproximadamente 10 mm de espesor, sin cambios significativos. Corazón de tamaño normal. Grandes vasos mediastínicos de calibre conservado. Escaso tejido en el mediastino anterior. No se observa linfonodos mediastínicos mayores de 10 mm de diámetro menor. Esqueleto torácico sin evidencias de lesiones destructivas.

IMPRESIÓN:
Cambios de aspecto postquirúrgico de resección de nódulo sólido del lóbulo inferior derecho. Restantes pequeños nódulos pulmonares bilaterales, sin variaciones. Engrosamiento pleural derecho, sin cambios.